Hallazgos:
Arbol traqueo bronquial principal permeable. El bronquio interlobar derecho se encuentra ocluido. Enfisema de distribución preferente centro lobulillar, más abundante hacia lóbulos superiores. Masa de 3.1 cm de límites relativamente bien definidos, que compromete el segmento posterior del lóbulo inferior izquierdo contactando el plano pleural. Derrame pleural derecho severo, que determina atelectasia de prácticamente todo el campo pulmonar derecho, dado que no se uso contraste no es posible determinar las características del derrame. El pulmón atelectásico muestra un borde convexo en el lóbulo inferior derecho que asociado a la oclusión bronquial ya comentada sugiere la presencia de una masa pulmonar a este nivel. Aorta torácica de calibre normal, con calcificaciones parietales, también presentes en las arterias coronarias. Adenopatías mediastínicas de ubicación paratraqueal inferior derecha de 15 mm, y subcarinales de 15 mm. No se reconoce lesiones suprarrenales.

Impresión:
Derrame pleural derecho masivo. Imagen sospechosa de masa pulmonar del lóbulo inferior derecho, se sugiere caracterizar con estudio contrastado. Masa periférica del lóbulo inferior izquierdo. Enfisema severo. Ateromatosis cálcica aorto coronaria. Adenopatías mediastínicas.